TC de tórax

Hallazgos:
Vía aérea principal permeable. No se observa focos de condensación ni derrame pleural. Persisten dos pequeños nódulos subpleurales bilaterales menores de 4 mm, sin variaciones. No han aparecido nuevos nódulos. No se observa derrame pleural. Grandes vasos del mediastino de trayecto y calibre conservados. Corazón de tamaño normal. Linfonodos mediastínicos de tamaño normal. Esqueleto torácico sin lesiones destructivas.

Impresión:
Pequeños nódulos pulmonares bilaterales sin variaciones.